Hallazgos:
Árbol tráqueo-bronquial principal permeable. Grandes vasos mediastínicos de trayecto y calibre normales. Las densidades pulmonares bilaterales practicamente han desaparecido. Las densidades del vértice del LSd impresionan corresponder a lesiones residuales. Nódulo de 4 mm en el segmento basal lateral del LII, sin cambios. Pequeños quistes pulmonares en el segmento apical del LID y lingular superior de hasta 14 mm, sin cambios. Fina banda atelectásica subpleural basal derecha. No se observa derrame pleural. Linfonodos mediastínicos de tamaño normal. Corazón de tamaño normal. Ateromatosis calcica aortica.

Impresión:
Signicativa disminución de las imágenes de embolia septica descritas en examen previo. Nódulo de naturaleza indeterminada en lóbulo inferior izquierdo sin cambios. Ateromatosis cálcica aórtica.